TC DE TÓRAX
HALLAZGOS: Árbol tráqueo bronquial principal permeable. No se observan imágenes de condensación. Banda atelectásica lingular. Tenues opacidades reticulares y en vidrio esmerilado distribuidas principalmente en segmentos anteriores y apicales de lóbulos superiores y superior de lóbulos inferiores. Enfisema centro lobulillar y paraseptal leve de predominio en lóbulos superiores. Nódulo sólido de 6 mm, de bordes angulados, en el segmento anterior del LSD (imagen 54) y pequeño nódulo de 3 mm en el segmento apico posterior del LSI (imagen 36). Superficies pleurales y pericardio sin alteraciones. Corazón de tamaño normal. Grandes vasos mediastínicos de calibre y trayecto conservado. Placas calcificadas, parietales aórticas. Adenopatías hiliares bilaterales, subaórticas y paratraqueales inferiores derechas, algunas con centro hipodenso, la de mayor tamaño mide 15 mm. No se observa lesiones destructivas en el esqueleto torácico.
IMPRESIÓN DIAGNÓSTICA: Enfisema pulmonar leve asociado a un tenue patrón reticular y en vidrio esmerilado de predominio en lóbulos superiores, sugerentes de alteración secundaria al habito tabáquico. Nódulo pulmonar del lóbulo superior derecho, de naturaleza indeterminada. Adenopatías mediastínicas e hiliares bilaterales inespecíficas.